Hallazgos: Tráquea y bronquios principales permeables. No se observan focos de condensación pulmonar ni nódulos sospechosos. Pequeñas bandas atelectásica en LM, língula y segmento superior del LII. Superficie pleural y pericárdica normales Grandes vasos mediastínicos de grosor y calibre normales. Ateromatosis calcificada en arco aórtico. Corazón de tamaño normal. No se observan linfonodos aumentados de tamaño. Cambios degenerativos en columna dorsal. No se observan lesiones óseas infiltrativas evidentes. Dilatación de la vena yugular derecha. Catéter reservorio para quimioterapia con extremo distal en vena braquiocefálica derecha.
Impresión: Examen sin hallazgos sugerentes de diseminación en el tórax Ateromatosis aortica.